Informe de TC de tórax
Descripción de hallazgos: Examen técnicamente adecuado, con adecuada opacificación de la arteria pulmonar y sus ramas. No se observan defectos de llene en el árbol arterial pulmonar compatibles con trombos. Tronco de la arteria pulmonar mide 26 mm. Corazón de tamaño aumentado a expensas de cavidades izquierdas, con relación VD/VI menor a 1. Grandes vasos mediastínicos de trayecto y calibre normales. Adenopatías mediastínicas paratraqueales bilaterales y subcarinales, la de mayor tamaño mide 19 mm. Leve derrame pleural bilateral, con componente cisural a derecha. Árbol traqueo bronquial principal permeable. Engrosamiento de las paredes bronquiales hacia los lóbulos inferiores. Focos de condensación y vidrio esmerilado bilateral, de mayor extensión en el lóbulo superior izquierdo y basal posterior del lóbulo inferior izquierdo. Opacidades nodulares centrolobulillares con patrón de árbol en brote en segmento posterior del lóbulo superior derecho y segmentos basales del lóbulo inferior izquierdo. Engrosamiento del intersticio peribroncovascular central y engrosamiento septal liso hacia los lóbulos inferiores. Nódulo pulmonar sólido de 8 mm en segmento basal lateral del lóbulo inferior derecho (imagen 241). Fractura antigua en sexto arco costal posterior derecho.
Impresión: Examen negativo para tromboembolismo pulmonar. Focos de condensación bilaterales, que pueden ser de origen inflamatorio- infeccioso. Cardiomegalia. Signos de edema pulmonar. Leve derrame pleural bilateral intracisural a derecha. Nódulo pulmonar derecho naturaleza indeterminada. Adenopatías mediastínicas.